Tomografía computada de tórax
Descripción de hallazgos: Tráquea y bronquios principales permeables. Nódulo pulmonar sólido no calcificado de 11 mm en el segmento anterior del lóbulo superior derecho. Nódulo en vidrio esmerilado de 7 mm en el segmento lingular inferior. Moderado enfisema pulmonar de distribución tanto centrolobulillar como paraseptal y predominio en lóbulos superiores. Aorta torácica con calcificación a nivel del arco. Calcificaciones coronarias. Corazón de tamaño normal. Derrame pericárdico laminar. Adenopatía paracardiaca anterior, de 6 mm, no observo otras adenopatías mediastínicas.
Impresión diagnóstica: Nódulos pulmonares, aquel descrito en el lóbulo superior derecho sugerente de corresponder a un nódulo neoplásico. Adenopatía mediastínica aislada. Moderado enfisema pulmonar.